Hallazgos: Vía aérea principal permeables, con algunas secreciones en el lumen de la traquea. Disminución de tamaño de los focos de condensación de los lóbulos inferiores. Los nódulos y opacidades nodulares pulmonares bilaterales no muestran variaciones significativas. Derrame pleural bilateral, de significativa menor cuantía que en estudio previo, ambos lados con catéteres de drenaje con extremos hacia las regiones posteriores. No se observa neumotórax. Grandes vasos mediastínicos de calibre conservado. Catéter yugular interno izquierdo con extremo insinuado en aurícula derecha. Corazón de tamaño normal. Linfonodos mediastínicos menores de 10 mm. Sonda enteral avanzada a abdomen. Osteopenia difusa.
Impresión: Focos de condensación bibasales de menor tamaño que en estudio previo. Nódulos y opacidades nodulares pulmonares bilaterales sin cambios. Derrame pleural bilateral de significativa menor cuantía.